DESCRIPCIÓN DE HALLAZGOS: Árbol traqueo-bronquial principal permeable. Pulmones adecuadamente insuflados, presentan múltiples lesiones sólidas bilaterales, de bordes lobulados y bien definidos, con centro de menor realce. La mayores de 13 cm a izquierda y 3.5 cm a derecha. Una de las lesiones invade la pared anterior del hemitórax derecho. Pericardio sin alteraciones. Corazón de tamaño normal. Grandes vasos mediastínicos de trayecto y calibre normales, con algunas placas ateromatosas aórticas y de troncos supra-aórticos. No se observan linfonodos mediastínicos aumentados de tamaño. Se identifica una lesión lítica de densidad de partes blandas en el aspecto posterior del cuerpo vertebral de T4. Hígado de contornos nodulares, presenta múltiples lesiones focales, la mayor de 130 cm que compromete casi la totalidad del domo hepático. Riñones con múltiples áreas de adelgazamiento cortical.
IMPRESIÓN: Múltiples lesiones sólidas pulmonares bilaterales, hepáticas y vertebral dorsal sugerentes de implantes secundarios de neoplasia primaria desconocida como primera posiblidad. Ateromatosis aórtica.